Informe de TC de tórax
Hallazgos: Árbol tráqueo-bronquial principal permeable. El tronco de la arteria pulmonar se observa dilatado, mide 3,4 cm. Aorta permeable, de calibre normal, presenta placas ateromatosas calcificadas en su pared. Corazón de tamaño normal. Ganglios calcificados en la ventana aortopulmonar y en mediastino medio, sin cambios. Pulmones bien insuflados, sin focos de condensación ni nódulos. Leve engrosamiento del intersticio axial peribroncovascular y presencia de algunos septos engrosados, sin variaciones con respecto a ultimo control. Áreas de atenuación en vidrio esmerilado aisladas, bilaterales, posiblemente secundarias a hipopinsuflación pulmonar. Derrame pleural laminar bilateral, de leve menor cuantía que en examen previo.
Impresión: Signos de congestión pulmonar sin variación con respecto a último examen.